Informe de TC de tórax

Hallazgos:
Examen limitado técnicamente por artefacto de movimiento. Árbol traqueo-bronquial principal permeable. Zonas de retículo subpleural asociado a bronquioloectasias por tracción mayor en lóbulos inferiores, sin panal. Pequeño foco de condensación en el lóbulo inferior derecho, periférico, inespecíficos. No se observan nódulos sospechosos. Superficies pleurales y pericardicas sin alteraciones. Silueta cardíaca de tamaño aumentado, dependiente de las cavidades izquierdas. Aorta de trayecto tortuoso, resto de grandes vasos de trayecto y calibre conservado. Ateromatosis calcificada aórtica y vasos supraaórticos. No se observan linfonodos mediastínicos aumentados de tamaño. Hipercifosis dorsal, cambios degenerativos multisegmentarios. No se observan lesiones traumáticas ni infiltrativas evidentes.

Impresión diagnóstica:
Enfermedad intersticial con elementos de fibrosis. Pequeño foco de condensación basal posterior derecho. Cardiomegalia. Ateromatosis aortica y vasos supraaórticos.